Hallazgos: Árbol traqueo-bronquial principal permeable. Se observan dos focos en vidrio esmerilado con engrosamiento septal liso en la periferia del segmento anterior del lóbulo superior derecho y en el segmento basal lateral del lóbulo inferior derecho este último de morfología redondeada. Superficies pleurales y pericardio sin alteraciones. Grandes vasos mediastínicos de trayecto y calibre normal. Ateromatosis aórtica y coronaria. Corazón de tamaño normal. No se identifican linfonodos mediastínicos mayores de 10 mm. No se observan lesiones óseas de aspecto agresivo. Hemangiomas en los cuerpos vertebrales T1 y T10.
Impresión diagnóstica: Neumonía multifocal con patrón indeterminado para COVID-19. Ateromatosis aórtica y coronaria. Hemangiomas vertebrales en T1 y T10.